Tomografía computada de tórax

Hallazgos:
Aorta torácica permeable. Pequeña placa de ateroma marginal calcificada en arco aórtico y placas de ateroma no calcificadas en aorta descendente, todas sin signos de complicación. No se observa calcificaciones en la aorta ascendente. No se identifica flap de disección, hematoma intramural ni cambios inflamatorios perivasculares. Orígenes de los troncos supraaórticos, tronco celíaco, arteria mesentérica superior y arterias renales permeables, sin zonas de estenosis. Medidas de la aorta: Segmento Medida (mm) Anillo valvular aórtico 22 x 26 Porción sinusal 31 x 30 x 31 Unión sino-tubular 27 x 28 Aorta ascendente proximal 31 x 34 Aorta ascendente distal 37 x 39 Arco aórtico transverso 28 x 25 Arco aórtico distal 25 x 24 Istmo 20 x 24 Aorta descendente 21 x 21 Aorta infradiafragmática 21 x 20 Aorta a la altura del tronco celíaco 18 x 20 Aorta a la altura de la arteria mesentérica superior 16 x 17 Aorta a la altura de las arterias renales 15 x 15 Aorta infrarrenal 14 x 14 Tronco de la arteria pulmonar de 26 mm de diámetro. Corazón aumentado de tamaño a expensas de crecimiento ventricular concéntrico izquierdo. También hay aumento de grosor de la pared del VI hasta 13 mm. Válvula aórtica tricúspide. Calcificaciones valvulares aórticas con compromiso de los tres velos, estimándose un área de apertura de aproximadamente 1.0 cm2 (no indexada) y un índice de calcio de 4971.5 UH. También se aprecia calcificación del anillo mitral. El origen de las arterias coronarias es normal. No se aprecian linfonodos mediastínicos aumentado de tamaño. Superficies pleurales y pericardio sin alteraciones. Tráquea y bronquios principales permeables. Sin imágenes de condensación ni nódulos sospechosos. Esqueleto torácico sin traumáticas ni destructivas. Pequeño quiste aspecto simple en polo superior del riñón izquierdo y focos de adelgazamiento cortical de ambos riñones, de aspecto cicatricial. Diástasis de rectos abdominales.

Impresión:
Signos de valvulopatía aórtica. Dilatación e hipertrofia ventricular izquierda. Ateromatosis aórtica.